Tomografía computada de tórax
Descripción de hallazgos: Adecuado contraste de la arteria pulmonar y sus ramas, no se observa defectos de llenado sugerentes de trombos. Tronco de la arteria pulmonar de calibre normal. Corazón aumentado de tamaño a expensas de las cavidades izquierdas. Aumento de grosor de la pared del VI. Calcificaciones de arterias coronarias. No se observa derrame pericárdico. Aorta de calibre normal, con placas de ateroma calcificadas parietales. No se identifican adenopatías ni derrame pleural. Ascenso de la cúpula frénica izquierda. Vía aérea principal permeable, con algunas secreciones en el lumen de la tráquea e impactaciones mucosas en la vía aérea distal de los lóbulos inferiores. No se observa focos de condensación ni nódulos de carácter sospechoso. Sin lesiones óseas de carácter agresivo. Lesión focal hepática hipodensa de 44 mm en el lóbulo izquierdo y lesión hipodensa exofítica renal izquierda, de aspecto quístico. Calcificación de 3 mm en el seno renal izquierdo, no obstructiva.
Impresión: Sin evidencias de tromboembolismo pulmonar. Ateromatosis aortocoronaria. Dilatación de cámaras cardíacas izquierdas e hipertrofia del VI. Ascenso diafragmático izquierdo.